Tomografía computada de tórax

Hallazgos:
Sepsis en estudio, Pseudomona en lavado bronquio-alveolar en tratamiento. Insuficiencia respiratoria grave. Se compara con examen del 26 de junio. Hallazgos. Vía aérea principal permeable. Tubo traqueal con extremo distal a 38 mm de la carina. Engrosamiento septal liso pulmonar bilateral. Algunos nódulos y opacidades nodulares periféricas peribroncovasculares de bordes mal definidos en pulmón derecho, de predominio superior. Prácticamente se ha resuelto el derrame pleural a derecha, actualmente laminar. Drenaje multipropósito en la región posterolateral basal del espacio pleural. Derrame pleural izquierdo moderado loculado, con engrosamiento difuso y realce de las hojas pleurales. El lóculo de mayor tamaño es basal posterior, tiene un espesor de 5,5 cm, otro lóculo más pequeño hacia la pleura mediastínica superior. Atelectasia del lóbulo inferior izquierdo. Trazas de enfisema centrolobulillar. Áreas de relleno alveolar en el segmento apicoposterior de lóbulo superior izquierdo. No se observa neumotórax. Grandes vasos mediastínicos permeables. Placas de ateroma calcificadas y no calcificadas parietales aórticas y en el origen de los troncos supraaórticos. Corazón aumentado de tamaño a expensas de cavidades izquierdas. No se observa derrame pericárdico. Extensas calcificaciones en arterias coronarias. Linfonodos mediastínicos aumentados de tamaño hasta 13 mm a nivel subaórtico. Pequeñas adenopatías en cadenas mamarias internas. Catéter central de inserción periférica a izquierda, con extremo distal en vena cava superior. Catéter yugular derecho con extremo también en vena cava superior. Sonda enteral avanzada a abdomen. No se observa lesiones óseas de carácter destructivo.

Impresión:
Moderado derrame pleural izquierdo loculado. Resolución del derrame pleural derecho. Atelectasia del lóbulo inferior izquierdo. Focos de relleno alveolar en el lóbulo superior izquierdo. Opacidades nodulares periféricas en el pulmón derecho, que pueden ser de origen inflamatorio. Signos de edema pulmonar. Cardiomegalia. Ateromatosis aortocoronaria. Pequeñas adenopatías hiliares, mediastínicas y en cadenas mamarias.